Descripción de hallazgos:
Arbol traqueobronquial principal permeable. En el segmento ápico-posterior del lóbulo superior izquierdo se observa una masa pulmonar de forma irregular, que mide 4,3 cm de diámetro mayor, presenta realce periférico tras la administración de contraste con algunas imágenes cavitadas y un área hipodensa intralesional lo cual indica necrosis. La lesión contacta ampliamente la pleura mediastínica, existiendo algunos signos de permeación del tejido adiposo mediastínico periesofágico. Nódulo de 3 mm en el mismo segmento que la masa antes descrita. No observo otros nódulos pulmonares. Moderado a severo enfisema de distribución preferentemente paraseptal y en lóbulos superiores. Opacidad reticular de distribución periférica asociada a áreas periféricas de condensación en ambos lóbulos inferiores, de predominio cortical. No observo derrame pleural. Pequeña hernia de Bochdalek póstero-lateral derecha. La aorta y la arteria pulmonar presentan calibre normal. Se observa una masa confluente con centro necrótico a nivel de la ventana aortopulmonar, de 3,7 cm de diámetro mayor, con aspecto de un conglomerado de adenopatías. Corazón de tamaño normal. No hay alteraciones pericárdicas. No observo lesiones óseas.

Impresión diagnóstica:
Masa pulmonar del lóbulo superior izquierdo, compatible con neoplasia broncogénica. Voluminoso conglomerado de adenopatías a nivel de la ventana aortopulmonar. Pequeño nódulo pulmonar en el mismo lóbulo de la masa descrita. Enfisema pulmonar moderado a severo asociado a fibrosis.